Informe de TC de tórax

Hallazgos:
Árbol traqueobronquial principal permeable. Atelectasia del lóbulo inferior izquierdo, de forma redondeada y características retráctiles, asociada a confluencia e incurvacion de estructuras broncovasculares, adyacente a un área de engrosamiento pleural focal con calcificaciones puntiformes, y un grosor de hasta 11 mm. Además se observan placas pleurales con algunas calcificaciones en hemitorax derecho. Pulmones de volumen normal, con patrón reticular tenue conformando una banda subpleural, asociado a algunos nódulos centrolobulillares subpleurales. Grandes vasos mediastínicos de trayecto y calibre conservado. Corazón de tamaño normal. Pericardio sin alteraciones. Linfonodos subaorticos de hasta 9 mm. El resto de linfonodos sin alteraciones.

Impresión:
Asbestosis pulmonar y enfermedad pleural relacionada a exposición al asbesto, atelectasia redonda del lóbulo inferior izquierdo.